Descripción de hallazgos:
Tráquea y bronquios principales permeables y de calibre normal. Pequeños divertículos en tráquea y bronquios principales. Persisten los nódulos y micronódulos de distribución aleatoria difusa y bilateral, que impresiona sin variaciones significativas respecto al estudio previo. No se observa condensación, derrame pleural ni neumotórax. Tejido tímico remanente sin variación. No se observa linfonodos mediastínicos mayores a 10 mm. Grandes vasos mediastínicos de trayecto normal. La arteria pulmonar de 27 mm. Corazón de tamaño normal. Sin derrame pericárdico. Clip metálico cervical anterior derecho. Esqueleto torácico sin lesiones infiltrativas. Contorno nodular en la mama derecha sin variaciones.

Impresión diagnóstica:
Nódulos y micronódulos compatibles con metástasis, sin variaciones.